Hallazgos: Tráquea y bronquios principales permeables. Engrosamiento parietal bronquial difuso algo más acentuado hacia ambas bases pulmonares y calcificaciones en la pared de la tráquea y en bronquios principales. Imágenes de vidrio esmerilado bilaterales con leve predominio en ambos ápices pulmonares que determinan un tenue patrón de mosaico. No se visualizan focos de condensación. Tampoco hay derrame pleural ni neumotórax. Atelectasia subsegmentaria lingular. Grandes vasos mediastínicos de trayecto . Mínima ateromatosis cálcica de la aorta. Tronco de la arteria pulmonar mide 37 mm. Destaca leve prominencia de calibre de arterias pulmonares segmentarias y subsegmentarias de forma difusa. Corazón aumentado de tamaño a expensas de ambas cámaras cardíacas. No visualizo derrame pericárdico. No se observa linfonodos mediastínicos aumentados de tamaño. Severa hipercifosis dorsal y cambios degenerativos multisegmentarios. Severo acuñamiento anterior y posterior, con presencia de gas en el cuerpo vertebral de D9. Disminución de altura y morfología bicóncava en el cuerpo vertebral de D2 y D11.
Impresión: Engrosamiento parietal bronquial difuso y imágenes en vidrio esmerilado que impresionan en contexto de patología pulmonar crónica. Signos de hipertensión pulmonar caracterizados por dilatación del tronco de la arteria pulmonar y aumento del calibre de arterias segmentarias y subsegmentarias. Cardiomegalia global. Severa hipercifosis dorsal y cambios degenerativos multisegmentarios. Severo acuñamiento anterior y posterior de D9 y morfología bicóncava D2 y D11